Antecedente clínico: Trasplante cardíaco. Síndrome febril. Alerta. Foco de condensación en segmento medial del LID con broncograma aéreo, sin cavitación. Otro foco más pequeño es visible en la periferia del segmento basal posterior derecha y dos pequeños focos en el segmento antero medial y la língula en el lado izquierdo. Engrosamiento bronquial y bronquiolar más evidente en el lóbulo inferiores derecha o asociado a algunos opacidades nodulares periféricas. Aumento de atenuación en vidrio esmerilado en ambos lóbulos superiores, mayor derecha de distribución preferentemente centrolobulillar. Derrame pleural izquierdo leve, sin evidente engrosamiento de la pleura en este examen sin uso de contraste endovenoso. Grandes vasos del mediastino de trayecto y calibre normal. Corazón con prominencia del VI. Leve derrame pericárdico. No se observan adenopatías mediastínicas o hiliares. No se observan lesiones óseas. Suturas metálicas esternales. Edema de las partes blandas superficial en la pared torácica.

IMPRESIÓN:
Compromiso infeccioso pulmonar multifocal mayor a derecha. Leve derrame pleural izquierdo. Leve derrame pericárdico. Se sugiere controlar.